INFORME DE TC DE TÓRAX
HALLAZGOS: Raíz aórtica, aorta ascendente y cayado aórtico de trayecto y calibre normales. Aorta descendente proximal de calibre normal (19 mm de diámetro). Aorta descendente distal dilatada (33 mm). A ese nivel se observa flap de disección con lumen falso de 27 mm y lumen verdadero de 5 mm. El flap de disección se continúa hacia segmentos de aorta abdominal, llegando hasta arterias iliacas (informe en angioTAC de abdomen). Superficies pleurales y pericárdicas sin alteraciones Corazón de tamaño normal. Tronco de la arteria pulmonar de calibre normal ( 24 mm). No de observan linfonodos mediastínicos aumentados de tamaño. Vía aérea principal permeable No se observan imágenes de condensación, derrame pleural ni nódulos mayores a 4 mm. Esqueleto torácico sin lesiones destructivas. .
IMPRESIÓN DIAGNÓSTICA: Disección aórtica Stanford B conocida.